Hallazgos:
Árbol tráqueo-bronquial principal permeable. Contenido en bronquio intermedio compatible con secreciones. Grandes vasos mediastínicos de trayecto y calibre normal. Placas de ateromas calcificadas en aorta torácica y troncos supraaórticos. Persiste engrosamiento del intersticio peribronquial asociado a áreas en vidrio esmerilado difuso de predominio bibasal. Focos de condensación que comprometen el lóbulo inferior izquierdo y segmento apicoposterior, de similar magnitud que examen previo. Extenso derrame pleural izquierdo, sin cambios respecto a estudio previo. Calcificaciones pleurales en base pulmonar derecha. No se observa linfonodos mediastínicos aumentados de tamaño. Corazón de tamaño normal. No se observa derrame pericárdico. Sonda enteral con extremo distal en abdomen. Tubo traqueal con extremo distal a 3,8cm de la carina. Catéter venoso subclavio derecho con extremo distal en vena cava superior. Dos catéteres venosos subclavios izquierdos, con extremo distal en vena cava superior e insinuado en aurícula derecha. Aumento generalizado de la densidad del tejido adiposo. Fractura del arco posterior C9 derecha.

Impresión diagnóstica:
Signos de edema pulmonar asociado a derrame pleural bilateral, extenso a izquierda, con focos de condensación en lóbulo inferior izquierdo y segmento apicoposterior, sin cambios significativos. Calcificaciones pleurales basales derecha. ¿pleurodesis? Ateromatosis cálcica aórtica y de troncos supraaórticos. Contenido endobronquial en bronquio segmentario derecho.